Hallazgos: Tráquea y bronquios principales permeables. Engrosamiento bronquial difuso y algunas secreciones en bronquios principales. Leve enfisema paraseptal y trazas de enfisema centrolobulillar. No se observa focos de condensación ni áreas de vidrio esmerilado. No se observan nódulos pulmonares de aspecto sospechoso. Superficies pleurales y pericardio sin alteraciones. Corazón de tamaño normal. Calcificaciones coronarias. Grandes vasos mediastínicos de trayecto y calibre conservado. Placas de ateroma calcificadas en el arco aórtico, aorta descendente y en vasos supraaórticos. No se observan linfonodos mediastínicos aumentados de tamaño. Esqueleto torácico sin lesiones de aspecto agresivo. El bazo impresiona levemente aumentado de tamaño, no completamente visible en este estudio.
Impresión diagnóstica: Sin evidencias de neumonía. Enfisema pulmonar. Ateromatosis aortocoronaria y de vasos supraaórticos.